Tomografía computada de tórax
Hallazgos: El pequeño nódulo pulmonar del lóbulo superior derecho paracisural no ha cambiado de tamaño. Nódulo calcificado en el segmento superior del lóbulo inferior izquierdo sin cambios. No han aparecido nuevos nódulos pulmonares. No se observa derrame pleural. El árbol tráqueo bronquial principal se observa permeable. No se observa linfonodos mediastínicos aumentados de tamaño. Cámaras cardiacas de tamaño normal.
Impresión: Pequeños nódulos pulmonares estables en tamaño.